INFORME DE TC DE TÓRAX
HALLAZGOS: Tráquea y bronquios permeables, de calibre normal. Engrosamiento bronquial bilateral. Enfisema pulmonar de predominio paraseptal, mayor en los lóbulos superiores. No se observan focos de condensación. Pequeños nódulos bilaterales, de hasta 4 mm de diámetro (al menos 5). No se observa derrame pleural. Grandes vasos del mediastino de trayecto conservado. Arteria pulmonar levemente aumentada de calibre, mide 30 mm. Corazón levemente aumentado de tamaño. No se observan adenopatías hiliares o mediastínicas. Linfonodo cervical inferior izquierdo prominente, mide 8 mm. No se observa lesiones óseas.
IMPRESIÓN: Pequeños nódulos pulmonares de naturaleza indeterminada. Enfisema pulmonar.